Descripción de hallazgos:
Tráquea y bronquios principal permeables. No se observan imágenes de condensación. Banda atelectásica cicatricial en segmento superior del lóbulo inferior derecho. Tenues opacidades reticulares en el aspecto basal posterior de ambos campos pulmonares, más acentuado a derecha, sin cambios. Nódulos pulmonares de hasta 4 mm en el lóbulo superior derecho (imágenes 120, 138, 159) y subpleurales de hasta 5 mm en lóbulo inferior izquierdo (imágenes de 170 y 252), los cuales no han varíado significativamente de tamaño. No han aparecido nuevos nódulos pulmonares. Trazas de enfisema pulmonar. No se observa derrame pleural. Pericardio sin alteraciones. Corazón de tamaño normal. Calcificaciones en vasos coronarios. Aorta torácica de calibre normal, con tenues placas ateromatosas mixtas y calcificaciones en vasos supraaórticos. No se han agregado adenopatías mediastínicas. Linfonodo calcificado subcarinal. No se han agregado lesiones óseas de aspecto agresivo. Hemangiomas cuerpos vertebrales dorsales sin cambios. Nódulos tiroideos bilaterales, uno a izquierda con calcificaciones gruesas, sin cambios significativos.

Impresión diagnóstica:
Estabilidad de los nódulos pulmonares bilaterales. Resto del estudio sin cambios significativos que consignar.